Tomografía computada de tórax
Hallazgos: Tráquea y bronquios principales permeables. Pequeño traqueocele posterolateral derecho. Leve engrosamiento septal liso bilateral y del intersticio axial. Atelectasias parcial de los lóbulos inferiores. Leve enfisema pulmonar paraseptal. Moderado derrame pleural bilateral, de mayor cuantía a derecha, sin signos de loculación. Corazón aumentado de tamaño, a expensas de cavidades izquierdas. Válvula mitral protésica. Calcificaciones coronarias. Pericardio fino. Leve dilatación del tronco pulmonar, mide 30 mm. Aorta torácica de calibre normal, con placas de ateroma calcificadas y no calcificadas, varias de superficie irregular, especialmente en aorta descendente, que se extienden a vasos supraaórticos, donde determinan estenosis mayor al 50% en arteria subclavia izquierda proximal y de alrededor del 50% del tronco arterial braquiocefálico derecho. Adenopatías paratraqueales superiores e inferiores bilaterales, subcarinales e hiliares de hasta 12 mm. Esqueleto tóracico sin lesiones traumáticas ni destructivas. Alambres de esternotomía continuos. Finos electrodos epicárdicos. Tiroides levemente aumentada de tamaño.
Impresión: Signos de edema pulmonar. Adenopatías mediastínicas e hiliares bilaterales. Derrame pleural bilateral, de moderada cuantía. Leve dilatación de la arteria pulmonar. Cardiomegalia. Ateromatosis aortocoronaria, con estenosis significativa de arteria subclavia izquierda proximal. Bocio difuso. Enfisema pulmonar.